Informe de TC de tórax

Hallazgos:
Vía aérea principal permeable. Persisten nódulos y masas cavitadas pulmonares bilaterales, las que han disminuido de tamaño respecto a exámenes previos, el más reciente del 19 de Junio del 2013, aumentando su contenido denso. Han aparecido dos pequeños focos de condensación en la periferia del lóbulo inferior derecho y un foco de condensación con áreas centrales de menor densidad que compromete parte de los segmentos basales del lóbulo inferior izquierdo. Opacidad en vidrio esmerilado pulmonar difusa bilateral mas acentuada que en estudios previos. No se observa derrame pleural ni neumotórax. Aorta torácica de calibre conservado, con placas de ateroma parietales calcificadas. Tronco de arteria pulmonar aumentado de calibre, mide 36 mm. Corazón aumentado de tamaño. Calcificaciones en arterias coronarias. Leve cantidad de líquido pericárdico. Linfonodos mediastínicos e hiliares de tamaño normal. Sonda enteral con extremo infradiafragmático. Imágenes hipodensas esplénicas y periesplénicas sin cambios.

Impresión diagnóstica:
Control de apergilosis pulmonar invasiva, con nódulos y masas cavitadas bilaterales de menor tamaño que en exámenes previos. Pequeños focos de condensación periféricos del lóbulo inferior derecho y foco de condensación de los segmentos basales del lóbulo inferior izquierdo de reciente aparición. Componente de vidrio esmerilado difuso en aumento, plantea infeccion por neumocystis. Signos de hipertension pulmonar.